TC DE TÓRAX
HALLAZGOS: Árbol tráqueo-bronquial principal permeable. Tenue calcificación de anillos traqueales y de bronquios principales, inespecífico. Pulmones bien insuflados, sin imágenes de condensación. Nódulos completamente calcificados, redondeados de hasta 3.5mm en ambos lóbulos superiores e inferiores. Opacidad nodular en vidrio esmerilado en el lóbulo inferior derecho de 10mm de diámetro, así mismo se identifica un nódulo mixto con centro hipodenso y un tenue halo en vidrio esmerilado, de bordes mal definidos, que mide 9.3mm (Im 111). Grandes vasos mediastínicos de trayecto y calibre normal. Ateromatosis calcificada del arco aórtico y coronarias. No se observa linfonodos mediastínicos aumentados de tamaño. No se observa derrame pleural. Corazón de tamaño normal.
IMPRESIÓN: Nódulo mixto en el lóbulo inferior izquierdo y opacidad nodular derecha, se sugiere control en 3 meses sin uso de contraste. Ateromatosis cálcica del arco aórtico y arterias coronarias.